Hallazgos:
Árbol tráqueo-bronquial principal permeable. Grandes vasos mediastínicos de trayecto y calibre normal. Pulmones bien insuflados, Sin nódulos Opacidad lineal parcialmente calcificada en el segmento posterior del lóbulo superior derecho, sin cambios con respecto a estudio previo. No se observa derrame pleural. No se observa linfonodos mediastínicos aumentados de tamaño. Corazón de tamaño normal. Placas de ateroma calcificados en aorta torácica y arterias coronarias.

Impresión:
Opacidad de aspecto cicatricial en lóbulo superior derecha Ateromatosis calcica aortica y coronaria